Informe de TC de tórax

Descripción de hallazgos:
Árbol traqueobronquial principal permeable, con algunas secreciones adheridas a sus paredes. Discreto aumento de grosor de las paredes bronquiales y focos de impactación mucosa. Enfisema centrolobulillar leve. Nodulo mixto de 22 mm con componente sólido central de 8 mm, ubicado en el limite entre el segmento posterior y apical del LSD (imagen 65). Numerosos nódulos centrolobulillares menores a 3 mm de diámetro, posiblemente asociado a bronquiolitis respiratoria. No se identifica derrame pleural ni pericárdico. Corazón de tamaño normal. Vasos mediastínicos de trayecto y calibre normales, con algunas placas ateromatosas aórticas y algunos en troncos supraaórticos. No se identifican adenopatías mediastínicas ni hiliares.

Impresión:
Nódulo subsólido mixto apical derecho. Si se confirma persistencia en control precoz (1-3 meses) debe considerarse lesión sospechosa ( del espectro adenoca). Enfisema leve. Signos de enfermedad de la vía aérea, caracterizada por engrosamiento bronquial y focos de impactación mucosa.